HALLAZGOS: Aorta abdominal permeable, de calibre conservado. Flap de disección que se extiende a la aorta ascendente hasta porciones visibles de aorta abdominal y arterias iliacas comunes. Se extiende hacia vasos supraaórticos, tronco braquio cefálico derecho, originándose tronco braquio cefálico derecho y del lumen falso. La arteria carótida común izquierda y la arteria ipsi lateral se originan del lumen verdadero. Existen numerosos puntos de reentrada. A nivel abdominal en el tronco celiaco, arteria mesentérica superior se originan del lumen falso. Arterias renales tienen origen tanto el lumen falso como el lumen verdadero, extendiéndose el flap de disección hasta ambas arterias iliacas comunes y los segmentos más proximales de ambas arterias renales. Arteria pulmonar y ramas principales permeables, de calibre conservado. Corazón de forma y tamaño normales. No se observa derrame pericárdico. Traquea y bronquios principales permeables, de calibre conservado. No se observa focos de condensación ni derrame pleural. Algunas bandas atelectásicas lineales bibasales. No se observa linfonodos mediastínicos mayores a 10 mm. En cortes abdominales bajos se observa formación quística renal derecha de aspecto posterior. Bosniask I. Algunas formaciones hipodensas hepáticas pequeñas, menores de 3 mm, posiblemente quísticas. Extensas várices perigástricas y periesofágicas.
IMPRESIÓN: Hallazgos compatibles con disección de aorta ascendente (tipo A) con extensión aorta abdominal y porción visible de ambas arterias iliacas comunes, según lo descrito. Formación de aspecto quístico simple renal derecho.